HALLAZGOS:
Árbol traqueo-bronquial principal permeable. No se observan imágenes de de condensación. Nódulos subpleurales poligonales, y nódulo de 3 mm en segmento lateral del LII sin cambios respecto a examen previo Superficies pleurales y pericardio sin alteraciones. Corazón de tamaño normal. Grandes vasos mediastínicos de trayecto y calibre normales. El tronco de la arteria pulmonar mide 20 mm, la raíz de la Aorta mide 30 mm. No se observan linfonodos mediastínicos aumentados de tamaño. Linfonodo retrocrural derecho sin cambios respecto a examen previo. No se observan lesiones óseas destructivas. Calcificaciones pariarticulares en el hombro derecho.

IMPRESIÓN:
Nódulo pulmonar inferior izquierdo sin cambios respecto a examen previo.